DESCRIPCIÓN DE HALLAZGOS:
Árbol tráqueo bronquial principal permeable. No se observa imágenes de condensación. El engrosamiento nodular en relación a la cisura menor de 5 mm (imagen 128) no muestra cambios. No han aparecido nódulos de carácter sospechoso. Persiste el engrosamiento subpleural posterior derecho ya conocido. Pequeñas opacidades de aspecto atelectásico adyacentes. No asocia derrame pleural ni calcificaciones pleurales. Pericardio sin alteraciones. Corazón de tamaño normal. Placas hipodensas parcialmente calcificadas aórticas. Grandes vasos mediastínicos de trayecto y calibre normales. Tronco de la arteria pulmonar de 22 mm de diámetro. No se observa linfonodos mediastínicos de tamaño aumentado. Esqueleto torácico sin lesiones destructivas ni infiltrativas evidentes. Pequeño nódulo tiroideo hipodenso derecho de 6 mm.

IMPRESIÓN:
Engrosamiento nodular en cisura menor sin cambios, benigno. Engrosamiento subpleural posterior derecho, inespecífico. Ateromatosis aórtica. Pequeño nódulo tiroideo derecho.